TC DE TÓRAX
DESCRIPCIÓN DE HALLAZGOS: Tráquea y bronquios fuentes permeables. Disminución del engrosamiento pleuroparenquimatoso en lóbulos superiores asociado a algunas bronquiolectasias que persisten. También han disminuido los focos en vidrio esmerilado periféricos de los lóbulos superiores. Se han resuelto practicamente en su totalidad los pequeños nódulos subpleurales que eran más numerosos en las regiones superiores, así como también el engrosamiento septal irregular. No se identifican condensaciones, derrame pleural ni neumotórax. Corazón de tamaño normal. Pericardio fino, sin derrame. Tenue calcificación en vasos coronarios izquierdos. Grandes vasos mediastínicos de calibre y trayecto conservado. No observo adenopatías mediastínicas ni hiliares. Esqueleto torácico sin lesiones agresivas evidentes. Nódulos tiroideos sin cambios.
IMPRESIÓN DIAGNÓSTICA: Disminución significativa de las opacidades en vidrio esmerilado, del engrosamiento septal y de los nódulos subpleurales. Estos hallazgos pueden estar en contexto de resolución favorable de la enfermedad que se controla. Algunos cambios fibróticos pleuropulmonares en lóbulos superiores, estables. Ateromatosis coronaria. Resto sin cambios.